Informe de TC de tórax

Hallazgos:
Tráquea y bronquios fuentes permeables. Cambios postquirúrgicos caracterizados por resección del lóbulo inferior derecho, con elementos de sutura en hilio. No se identifican lesiones endobronquiales en control actual. Diminución de volumen del campo pulmonar derecho, con leve ascenso de la cúpula diafragmática. No se observan focos de condensación ni nódulos sospechosos. Finas bandas atelectásicas en lóbulos superior derecho y medio. Superficies pleurales y pericardio sin alteraciones. Corazón de tamaño normal. Grandes vasos mediastínicos de calibre normal. Como variante la carótida común izquierda nace del tronco arterioso braquiocefálico derecho. No se identifican linfonodos mediastínicos mayores de 10mm. Pequeño linfonodo prevascular de 7 mm, sin cambios. Esqueleto torácico sin lesiones agresivas evidentes. Puente óseo entre el séptimo arco costal posterior derecho y la apófisis transversa de T6, y un pequeño cuerpo óseo corticado adyacente al arco costal, posiblemente de origen secuelar traumático. Esteatosis hepática.

Impresión:
Cambios postquirúrgicos con resección del lóbulo inferior derecho. Estudio torácico sin hallazgos patológicos significativos. Esteatosis hepática.